Descripción de hallazgos:
Tráquea permeble. Neumonectomía izquierda. Desviación de estructuras mediastínicas hacia la izquierda. Espacio post neumonectomía izquierdo con pared engrosada en forma difusa, con contenido líquido y una imagen nodular con densidad de partes blandas de 23 mm en la pared posterior del tercio superior, de mayor tamaño que en estudio previo. Enfisema pulmonar de predominio centrolobulillar moderado derecho. Banda parenquimatosa densa en el lóbulo inferior derecho. Opacidades nodulares mal definidas de hasta 5 mm en el segmento basal posterior del lóbulo inferior derecho y tenue vidrio esmerilado peribroncovascular en el lóbulo superior derecho, no presentes en examen previo. Corazón de tamaño normal. Grandes vasos mediastínicos de trayecto y calibre normales. No se observa derrame pericárdico. No se observa linfonodos mediastínicos aumentados de tamaño. Esqueleto torácico sin lesiones traumáticas ni infiltrativas evidentes. Reservorio de quimioterapia en región pectoral izquierda con extremo en unión aurícula derecha-vena cava inferior.

Impresión:
Control de Ca pulmonar con neumonectomía izquierda. Engrosamiento parietal nodular en el espacio pleural izquierdo, de mayor tamaño que en estudio previo, que puede reflejar recidiva. Opacidades nodulares pulmonares y vidrio esmerilado a derecha, inespecíficas, pudieran ser de origen inflamatorio. Enfisema pulmonar moderado derecho.